Tomografía computada de tórax
Descripción de hallazgos: Examen técnicamente limitado por artefacto de movimiento. Árbol tráqueo-bronquial principal permeable. Se observa regresión parcial de los focos de condensación y densidades parcheadas en vidrio esmerilado visibles en estudio previo, con aparición de nuevos focos de vidrio esmerilado de similares características en otras zonas. Condensación y atelectasia de segmentos basales posteriores de los lóbulos inferiores. Derrame pleural bilateral leve, mayor a derecha, de similar cuantía que en estudio previo. Linfonodos del tejido adiposo epipericárdico levemente aumentados de tamaño. Corazón de tamaño aumentado. Grandes vasos mediastínicos de trayecto conservado. Aumento del calibre de la arteria pulmonar, con diámetro de 29 mm. Vía venosa central subclavia derecha con extremo distal en unión de vena cava superior y aurícula derecha. Sonda esofágica con extremo distal en estómago y drenaje subhepático sin cambios.
Impresión: Regresión parcial del compromiso alveolar bilateral con aparición de algunas otras opacidades en vidrio esmerilado, no específicas. Podrían estar en contexto neumonia organizada o la evolución de un compromiso infeccioso. Derrame pleural bilateral leve.